Tomografía computada de tórax

Hallazgos:
Corazón y vasos mediastino de calibre y configuración habituales. No observo alteración de la pleura, ni pericardio. No hay evidencia de adenopatías hiliares ni mediastínicas. Superficies pleurales sin alteraciones. Tráquea y grandes bronquios permeables, parénquima pulmonar de volumen y arquitectura conservados. Discreta opacidad hipo ventilatoria basal posterior bilateral.

Impresión diagnóstica:
Sin hallazgos de significado patológico.